Tomografía computada de tórax
Hallazgos: Tráquea y bronquios principales permeables. Persisten los múltiples nódulos pulmonares bilaterales, sin bien han disminuido de tamaño, a modo de ejemplo el nódulo en el segmento basal posterior del lóbulo inferior derecho mide 20 mm. vs 26 mm. en estudio previo. No se observa nuevos nódulos pulmonares. En la región supraclavicular izquierda un ganglio que en estudio previo medía 18 mm., en el estudio actual mide 10 mm. Corazón y grandes vasos de calibre y trayecto normal. No observo derrame pleural ni derrame pericárdico. Reservorio de quimioterapia en pared torácica superior izquierda con extremo de catéter en tronco venoso izquierdo. No se demostró lesiones óseas sospechosas.
Impresión diagnóstica: Neoplasia diseminada con implantes pulmonares, que han disminuido de tamaño. Disminución de tamaño de adenopatía supraclavicular izquierda.